Informe de TC de tórax

Hallazgos:
Vía aérea principal permeable.Discreto engrosamiento bronquial en los lóbulos superiores. No se observa focos de condensación, de vidrio esmerilado ni nódulos pulmonares de carácter sospechoso. No se identifica neumotórax ni derrame pleural. Pequeños nódulos hipodensos tiroideos bilaterales y en el istmo. Grandes vasos mediastínicos de calibre normal, algunas calcificaciones parietales aórticas. Corazón de tamaño normal. No se observa derrame pericárdico. No se observaron adenopatías ni lesiones óseas de carácter agresivo. Foco de enostosis escapular derecho. Pequeño nódulo ovalado con densidad líquida de 14 mm en los planos cutáneo y subcutáneo superficial de la región axilar derecha, de aspecto quístico.

Impresión diagnóstica:
Examen sin evidencias de neumonía. Nódulos tiroideos. Ateromatosis aórtica.